TC de tórax

Descripción de hallazgos:
Árbol traqueo-bronquial principal permeable. Pulmones adecuadamente insuflados, sin imágenes de condensación. Nódulo de 4 mm en el segmento anterior del lóbulo superior izquierdo (imagen 131), sin cambios. Se ha resuelto el leve derrame pleural y las atelectasias visibles en el examen previo. Corazón de tamaño normal. Pericardio sin alteraciones. Grandes vasos mediastínicos de trayecto y calibre normales. Mínima ateromatosis aórtica. No se observan linfonodos mediastínicos aumentados de tamaño. Pequeños linfonodos pericardiofrénicos de 4 mm. Esqueleto torácico sin evidencia de lesiones traumáticas ni destructivas. Nódulo tiroideo izquierdo de 8 mm.

Impresión diagnóstica:
Nódulo pulmonar izquierdo indeterminado, estable. Mínima ateromatosis aórtica. Nódulo tiroideo izquierdo.